Tomografía computada de tórax

Hallazgos:
En el territorio vascular pulmonar no se observan defectos de llene que sugieran trombos. El tronco de la arteria pulmonar levemente aumentado de calibre, mide 30 mm. Corazón de tamaño normal. La relación VD - VI es menor de 1. No se observan trombos intracavitarios. Aorta torácica de trayecto y calibre conservado. No se observan adenopatías mediastínicas o hiliares. Tráquea y bronquios permeables, de calibre normal. Parénquima pulmonar sin focos de condensación ni nódulos sospechosos. Opacidades lineales de aspecto atelectásico en las regiones posteriores bilaterales. Superficies pleurales normales, sin derrame. Estructura ósea sin lesiones destructivas o infiltrativas.

Impresión:
Examen sin hallazgos sugerentes de tromboembolismo pulmonar. Leve aumento de calibre de la arteria pulmonar.